INFORME DE TC DE TÓRAX
HALLAZGOS: Aorta torácica de calibre y trayecto conservados en todos sus segmentos. La aorta ascendente mide 25 mm, y la descendente 20 mm, sin dilatación aneurismática. No se observa hematoma intramural, úlcera penetrante ni flaps de disección. Placas de ateroma calcificadas Tronco de la arteria pulmonar de 25 mm de diámetro. Corazón de tamaño normal. Linfonodos mediastínicos de tamaño normal. Superficies pleurales y pericardio sin alteraciones. Árbol traqueo-bronquial principal permeable. Atelectasia pasiva del lóbulo inferior izquierdo, asociado a imagen en vidrio esmerilado adyacentes a gran hernia hiatal con contenido omental y gástrico. Nódulo tiroídeo hipodenso de 22 mm, parcialmente calcificado con extensión intratorácica y retrotraqueal.
IMPRESIÓN: Ateromatosis aórtica. Atelectasia pasiva subsegmentaria del lóbulo inferior izquierdo, secundaria a hernia hiatal. Ateromatosis cálcica aórtica. Nódulo tiroídeo derecho.